Informe de TC de tórax
Descripción de hallazgos: Árbol tráqueo-bronquial principal permeable. No se observa focos de condensación. Múltiples nódulos pulmonares sólidos bilaterales, de distintos tamaños y de centro hipodenso, algunos de ellos cavitados, el mayor mide 22 mm de diámetro, ubicado adyacente a la cisura mayor izquierda. Nódulo en vidrio esmerilado de 13 mm en el segmento posterior del lóbulo superior derecho. No se observa derrame pleural. Grandes vasos mediastínicos de calibre normal. Cavidades cardíacas de tamaño normal. Calcificaciones en arterias coronarias. Finas calcificaciones en plano valvular mitral. No se observa derrame pericárdico. Linfonodos periesofágicos de hasta 12 mm. Tiroides difusamente aumentada de tamaño, con algunos nódulos hipodensos de hasta 5 mm, parcialmente calcificados. Engrosamiento parietal del esófago distal, asociado a dilatación proximal con contenido líquido.
Impresión: Múltiples nódulos pulmonares bilaterales compatibles con implantes secundarios. Engrosamiento parietal neoplásico del esófago distal y adenopatías regionales, compatibles con diagnóstico de referencia. Bocio nodular. Ateromatosis cálcica de arterias coronarias.